Antecedentes clínicos: CA de colon. Nódulos pulmonares.
Descripción de hallazgos: Persisten los numerosos nódulos pulmonares bilaterales, con discreto aumento de su tamaño no mayor de 1 mm. No han aparecido otros nódulos. No se observan focos de condensación. Superficies pleurales normales. Grandes vasos del mediastino de trayecto y calibre conservado. Corazón de tamaño normal. No se observan linfonodos hiliares o mediastínicos aumentados de tamaño. No se identifican lesiones óseas.
Impresión: Nódulos pulmonares bilaterales compatibles con metástasis, con discreto aumento de sus diámetros.